TC de tórax

Hallazgos:
Árbol traqueo-bronquial principal permeable. No se observa focos de condensación. Pequeño nódulo sólido de 3 mm en segmento posterior de lóbulo inferior izquierdo, de aspecto indeterminado, estable. No se observa nódulos de morfología sospechosa ni signos de enfermedad intersticial. No se observa derrame pleural. Corazón de tamaño normal. Pequeña calcificación en arteria coronaria descendente anterior. Pericardio sin alteraciones. Grandes vasos mediastínicos de calibre normal. En particular, el tronco de la arteria pulmonar es de calibre normal. No se observa linfonodos mediastínicos aumentado de tamaño. Esqueleto torácico sin lesiones óseas traumáticas ni destructivas.

Impresión:
Examen sin hallazgos patológicos.